TOMOGRAFÍA COMPUTADA DE TÓRAX
DESCRIPCIÓN DE HALLAZGOS: Árbol traqueo-bronquial principal permeable. Leve engrosamiento bronquial concéntrico bilateral. Focos de atenuación en vidrio esmerilado, periféricos, en todos los lóbulos, algunos nodulares con distribución peribroncovascular, que afecta menos del 10% del volumen pulmonar total. No se observan nódulos pulmonares sospechosos Superficies pleurales y pericardio sin alteraciones. Corazón de tamaño normal. Grandes vasos mediastínicos de trayecto y calibre normales. No se observan linfonodos mediastínicos aumentados de tamaño. Cambios degenerativos en columna dorsal. De forma incidental se observa disminución de la densidad del parénquima hepático en forma difusa.
IMPRESIÓN: Hallazgos compatibles con patrón típico de neumonía por COVID 19. Esteatosis hepática leve.